Antecedentes:
Enfermedad renal crónica terminal en peritoneodiálisis, nefrectomizado, sepsis sin foco. Se compara con tomografía de agosto de 1017.

Descripción de hallazgos:
Vía aérea principal permeable. Leve engrosamiento de paredes bronquiales. No se observa focos de condensación. Tenues opacidades peribroncovasculares en vidrio esmerilado en el segmento posterior del lóbulo superior derecho y en el lóbulo superior izquierdo. Atelectasias bibasales. No se observa nódulos sospechosos. Derrame pleural laminar derecho. Grandes vasos mediastínicos permeables y de calibre conservado. Calcificaciones parietales aórticas y en el origen de los troncos supraaórticos. Corazón aumentado de tamaño, con crecimiento de VI. No se observa derrame pericárdico. Linfonodos paratraqueales superiores e inferiores derechos, subaórticos, retropectorales izquierdos e hiliares derechos levemente aumentados de tamaño hasta 11 mm. Catéter central derecho con extremo distal insinuado en aurícula derecha. Aumento de densidad de las partes blandas de la región cervical inferior derecha, adyacentes al acceso el catéter central, de aspecto aspecto inflamatorio. Esqueleto torácico sin lesiones infiltrativas. Pequeña calcificación de 4 mm adyacente al pilar diafragmático derecho, inespecífica.

Impresión diagnóstica:
Pequeños focos de vidrio esmerilado en los lóbulos superiores, de aspecto inflamatorio. Derrame pleural laminar derecho. Dilatación ventricular izquierda. Pequeñas adenopatías mediastínicas bilaterales e hiliares derechas. Ateromatosis aórtica.